Tomografía computada de tórax
Hallazgos: Árbol traqueobronquial principal permeable. Tubo traqueal a 22 mm de la carina. Se han definido focos de condensación periféricos en el lóbulo superior izquierdo de densidad heterogénea, hacia la língula con base pleural. Han disminuido significativamente los focos de relleno alveolar pulmonares derechos persistiendo tenue vidrio esmerilado parcheado y discreto engrosamiento septal. Enfisema centrolobulillar en el lóbulo superior derecho. Atelectasia parcial del lóbulo inferior izquierdo. Moderado derrame pleural bilateral, de mayor cuantía que en estudio previo. Corazón de tamaño aumentado, con relación VD/VI > 1. No se observa derrame pericárdico. Tronco de la arteria pulmonar mide 32 mm. Catéter venoso central yugular izquierdo con su extremo distal en vena braquiocefálica izquierda. Defecto de llene periférico en la vena yugular interna derecha, compatible con trombo. No se observa linfonodos mediastínicos aumentados de tamaño. Esqueleto torácico sin lesiones traumáticas ni infiltrativas evidentes. Escoliosis dorso-lumbar de convexidad a izquierda. Sonda enteral con extremo distal en estómago.
Impresión: Focos de condensación del lóbulo superior izquierdo, que pudiesen estar en contexto de infarto pulmonar o neumonía organizada. Moderado derrame pleural bilateral, de mayor cuantía que en estudio previo. Leve enfisema pulmonar. Trombosis parcial de vena yugular derecha. Cardiomegalia. Tronco de la arteria pulmonar de calibre aumentado. Resto del examen sin variación significativa.